TC de tórax

Hallazgos:
Vía aérea central permeable. Atelectasia del lóbulo inferior derecho y parcial del lóbulo medio de aspecto crónico. Engrosamiento septal liso de predominio en lóbulos superiores, mayor a izquierda, asociado a focos de vidrio esmerilado. No se observan focos de condensación. Nódulo sólido de 5 mm en la língula (imagen 119) no visualizado en estudio previo. Otros pequeños nódulos subpleurales en el segmento anterior de lóbulo superior izquierdo de hasta 4 mm (imagen 89 y 94). Derrame pleural derecho laminar. Corazón de tamaño normal. No se observa derrame pericárdico. Dilatación del tronco de la arteria pulmonar, mide hasta 33 mm. Resto de grandes vasos mediastínicos de calibre conservado. Severa escoliosis dorsolumbar de curvatura derecha, con rotación de cuerpos vertebrales que determina acentuada deformidad del tórax con desviación de las estructuras mediastínicas. No se observan lesiones óseas de aspecto agresivo. Anquilosis de los elementos posteriores vertebrales dorsales. Nefrolitiasis bilateral.

Impresión:
Ocupación alveolar bilateral, puede estar en contexto de edema pulmonar y menos probablemente en contexto inflamatorio - infeccioso. Controlar. Signos de hipertensión pulmonar. Severa escoliosis dorsolumbar con marcada deformidad del tórax y disminución de volumen del parénquima pulmonar derecho. Atelectasia crónica del lóbulo inferior derecho y parte del lóbulo medio.